Tomografía computada de tórax
Hallazgos: Vía aérea central permeable. Masa periférica del segmento medial del lóbulo medio con invasión del tejido graso mediastínico adyacente, que mide 41 mm de diámetro mayor, versus 39 mm estudio previo (imagen 205). Masa del segmento basal medial del lóbulo inferior derecho, periférica y en contacto pleural, la que mide 35 mm versus 29 mm estudio previo (imagen 272). Cicatrices lineales en lóbulo inferior derecho sin cambios. Opacidades tenues y mal delimitadas en lóbulos superiores y segmentos superior del lóbulo inferior izquierdo, sin cambios significativos. Moderado enfisema pulmonar, sin cambios. No hay derrame pleural ni pericárdico. Corazón y grandes vasos de calibre y trayecto normal, no observo adenopatías hiliares ni mediastínicas. No se demostró adenopatías mediastínicas. Calcificación ateromatosa aórtica, y coronaria.
Impresión: Control de neoplasia pulmonar, aumento de tamaño de masas pulmonares. Resto sin cambios.